TC DE TÓRAX

DESCRIPCIÓN DE HALLAZGOS:
Examen técnicamente adecuado, con buena opacificación de la arteria pulmonar y sus ramas. No se observan defectos de llene endovasculares en el árbol arterial pulmonar compatibles con trombos. Tronco de la arteria pulmonar de 21 mm de diámetro. Relación VD/VI mayor a 1. Grandes vasos mediastínicos sin alteraciones. Linfonodos mediastínicos de tamaño normal. Corazón de tamaño normal. Árbol traqueo-bronquial principal permeable. Fístula traqueoesofagica, en el tercio medio del esófago. Pulmones adecuadamente insuflados. Nódulo espiculado de 12 mm en el segmento basal posterior del lóbulo inferior derecho, rodeado por opacidad en vidrio esmerilado. Nódulo calcificado de 4 mm en el segmento posterior del lóbulo superior derecho. Derrame pleural bilateral. Hígado disminuido de tamaño, de superficie heterogénea y bordes nodulares, sin lesiones focales evidentes. Filtro de vena cava inferior. Asas de intestino delgado y colon presentan paredes engrosadas, con aumento de atenuación del tejido adiposo adyacente y moderada cantidad de líquido libre intraabdominal. Riñones de forma y tamaño conservado. Hidronefrosis izquierda. Divertículo duodenal. Aorta con numerosas placas de ateroma calcificadas en su pared.

IMPRESIÓN DIAGNÓSTICA:
Examen negativo para tromboembolismo pulmonar. Signos de sobrecarga ventricular. Nódulo calcificado derecho de aspecto benigno. Nódulo del lóbulo inferior derecho, altamente sospechoso. Derrame pleural bilateral. Fistula traqueoesofagica. Signos de dano hepático crônico. Diverticulo duodenal. Hidronefrosis izquierda, sin factor obstructivo evidente. Los hallazgos descritos em relacion a asas de intestino delgado y colon se encuentran probablemente en el contexto infeccioso. Filtro de vena cava. Ateromatosis calcica de aorta abdominal. /addendum 6/8/2012 Addendum escrito por: Dra. [NOMBRE] Addendum: No se observan defectos de llene endovasculares compatibles con trombos. Tronco de arteria pulmona de 21 mm. Relación VD/VI mayor a 1. Grandes vasos mediastínicos sin alteraciones. Linfonodos mediastínicos de tamaño normal. Corazón de tamaño normal. Árbol traqueobronquial permeable. Nódulo mal delimitado de 12 mm en el segmento basal posterior del lóbulo inferior derecho, rodeado por opacidad en vidrio esmerilado, de naturaleza indeterminada. Nódulo calcificado de 4 mm en el segmento posterior del lóbulo superior derecho. Derrame pleural bilateral. Abdomen sin cambios. IMPRESIÓN TOMOGRAFICA: Examen negativo para TEP. Nódulo del lóbulo inferior derecho, de naturaleza indeterminada. Nódulo calcificado derecho, benigno. Derrame pleural bilateral. Signos de daño hepático crónico. Hidronefrosis izquierda, sin factor obstructivo evidente. Los hallazgos descritos en relación a asas de intestino se encuentran probablemente en un contexto infeccioso. Filtro de vena cava. Ateromatosis calcica de aorta abdominal.